TC de tórax

Antecedentes clínicos:
Tumor periampular.

Hallazgos:
Vía aérea permeable. No se observan focos de condensación. Numerosos pequeños nódulos pulmonares bilaterales redondeados y de contorno bien delimitado, de hasta 4 mm. Reticulado y aumento de atenuación en vidrio esmerilado periférico bilateral. Pleura normal. Aorta de calibre conservado. Placa de ateroma en el cayado gruesa y de contorno irregular. Placa calcificada en el territorio coronario izquierdo. Arteria pulmonar aumentada de calibre, mide 31 mm. Corazón de tamaño normal. Linfonodos mediastínicos e hiliares de tamaño normal. Estructura ósea sin lesiones destructivas o infiltrativas. Cambios degenerativos de columna dorsal.

Impresión:
Pequeños nódulos pulmonares bilaterales de naturaleza indeterminada. Reticulado y vidrio esmerilado periférico bilateral que puede estar en contexto de una enfermedad intersticial inicial. Placa de ateroma compleja en el cayado aórtico.